Tomografía computada de tórax

Hallazgos:
Vía aérea principal permeable. No se observa focos de condensación ni nódulos pulmonares sospechosos. No se observa neumotórax ni derrame pleural. Superficie pleural lisa. No se identifica imágenes quísticas en las superficies pulmonares. Grandes vasos mediastínicos de calibre normal. Corazón de tamaño normal. No se identifica adenopatías mediastínicas hiliares ni axilares. Mínimo neumomediastino anterior. Esqueleto torácico sin lesiones destructivas.

Impresión:
Mínimo neumomediastino.